Hallazgos: Árbol traqueo-bronquial principal permeable. Persiste atelectasia subsegmentaria del LII, de aspecto residual. Dos pequeños nódulos de 2 y 3 mm en el segmento lateral del LII, sin cambios significativos (im 106 y 120). Pleura y pericardio sin alteraciones. Corazón de tamaño normal. Grandes vasos mediastínicos de trayecto y calibre normales. Linfonodos mediastínicos de tamaño normal. Linfonodos hiliares de hasta 9 mm a izquierda, que previamente correspondían a pequeños linfonodos de 5 mm. Esqueleto torácico sin lesiones de aspecto agresivo. Reservorio de quimioterapia con catéter con extremo distal en vena cava superior.
Impresión diagnóstica: Pequeños nódulos pulmonares izquierdos de aspecto indeterminado, estables. Adenopatías hiliares, inespecíficas.